TC de tórax

Hallazgos:
Árbol traqueo-bronquial principal permeable. Leve engrosamiento de paredes bronquiales. Engrosamiento septal liso de predominio basal. Opacidades en vidrio esmerilado peribroncovascular difuso mayor en lóbulos inferiores. Destaca un foco en vidrio esmerilado algo redondeado en segmento superior del LII. Leve derrame pleural derecho sin signos de loculación. Cardiomegalia de predominio biauricular. Calcificaciones coronarias y en plano valvular aórtico y mitral. Pericardio fino. Tronco de arteria pulmonar mide 31 mm, sin cambios. Dilatación de arterias bronquiales e imágenes aneurismáticas en la región paratraqueal inferior izquierda sin cambios. Aorta torácica de calibre normal con finas placas ateromatosas. Catéter venoso yugular izquierdo con extremo distal en AD. No se observan linfonodos mediastínicos aumentados de tamaño. Esqueleto torácico sin lesiones de aspecto agresivo.

Impresión diagnóstica:
Signos de congestión pulmonar asociado a leve derrame pleural derecho. Opacidad en vidrio esmerilado en lóbulo inferior izquierdo, que pudiera tener origen inflamatorio-infeccioso. Cardiomegalia de predominio biauricular. Degeneración cálcica valvular aórtica y mitral. Signos de hipertensión pulmonar sin cambios. Ateromatosis aortocoronaria.